TC de tórax
Hallazgos: Arbol tráqueo bronquial principal permeable. Parénquima pulmonar de transparencia normal, sin áreas de condensación, nódulos ni masas pulmonares, tampoco se demostró compromiso intersticial. Estructuras vasculares mediastínicas de calibre normal. No observo adenopatías mediastínicas. Hay una vía venosa central subclavia derecha derecha con extremo distal a nivel de la cava superior. Cabe destacar disminución de la densidad espontánea del pool sanguineo, compatible con anemia. Corazón de tamaño normal. No observo alteraciones pericárdicas.
Impresión: Sin evidencia de neumonia.